TC DE TÓRAX

DESCRIPCIÓN DE HALLAZGOS:
Se obtuvo buena representación del tronco y las ramas de la arteria pulmonar. No se observan defectos de llenado sugerentes de trombos. No se observa derrame pericárdico ni derrame pleural. Se observan al menos al menos 8 nódulos menores a 8mm en el lóbulo medio, 10 nódulos menores a 11mm en el lóbulo inferior derecho, 10 nódulos menores a 12mm en el lóbulo inferior izquierdo, y 1 nódulo de 10mm en el lóbulo superior izquierdo. El calibre de las arterias bronquiales se encuentra dentro de lo normal. Traquea y bronquios principales permeables. Corazón de tamaño normal. No hay derrame pericardio. Incidentalmente se observa hígado heterogéneo, de bordes nodulares, que impresionan corresponder a múltiples lesiones focales. Lesion focal exofítica en riñon izquierdo. Masa suprarenal derecha.

IMPRESIÓN:
Examen negativo para tromboembolismo pulmonar. Multiples nodulos pulmonares sugerentes de implantes ecundarios. Higado heterogeneo que impresiona presentar multiples lesiones focales. Lesion focal renal izquierda. Masa suprarenal derecha. Para mejor caracterización de los hallazgos se sugiere complementar estudio con Tomografia de abdomen y pelvis con contraste trifasico.